Tomografía computada de tórax

Hallazgos:
Traqueostomía aparentemente bien situada. Traquea y bronquios fuentes permeables. Tubo endotraqueal con extremo a 1 cm de la carina. Abundantes secreciones en la vía aérea, proximal a la traqueostomía y en los bronquios segmentarios de los lóbulos inferiores. Persiste atelectasia de gran parte de los lóbulos inferiores. Leve derrame pleural bilateral de menor cuantía que en exámenes previos. Existe engrosamiento y realce de ambas pleuras. Imágenes de gas en el espesor de los derrames. Se ha instalado tubo de drenaje a derecha, cuyo extremo se encuentra en la región posteromedial en relación al derrame. A izquierda persiste el catéter tipo pig tail. Respecto a examen del 7 de octubre 2013, la colección mediastínica hidroaérea periesofágica persiste de similar tamaño, disminuyendo levemente su componente de gas. Tubo de drenaje mediastínico con extremo en la región paraaórtica derecha. Grandes vasos y corazón sin variaciones significativas, persistiendo trombo periférico en la vena yugular interna izquierda. Linfonodos mediastínicos aumentados de tamaño, sin cambios. Prótesis esofágica sin variaciones.

Impresión diagnóstica:
Colección hidroaérea mediastínica periesofágica, sin variaciones. Derrame pleural bilateral leve de menor cuantía que en examen previo. Resto del estudio sin variaciones significativas.